Tomografía computada de tórax

Descripción de hallazgos:
Arbol tráqueo bronquial principal permeable. No se observan focos de condensación. Nódulo pulmonar sólido de 6 mm en segmento superior del lóbulo inferior derecho, sin cambios significativos respecto a estudio previo. No han aparecido otros nódulos. No se observa derrame pleural. Pericardio sin alteraciones. Corazón de tamaño normal. Grandes vasos mediastínicos de trayecto y calibre normales. No se observa linfonodos mediastínicos aumentados de tamaño. Esquelete torácico sin lesiones de aspecto agresivo.

Impresión:
Nódulo pulmonar derecho estable por más de 2 años, lo que sugiere benignidad.